TOMOGRAFÍA COMPUTADA DE TÓRAX

DESCRIPCIÓN DE HALLAZGOS:
Tronco de la arteria pulmonar, rama izquierda y derecha y sus principales ramas lobares se observan permeables, alcanzan una adecuada opacificación, la arteria pulmonar alcanza hasta 2,5 cms. de diámetro a nivel de su tronco principal. Corazón de tamaño normal, la relación ventrículo derecho, ventrículo izquierdo es menor a 1. Campos pulmonares regularmente expandidos, presentan moderado derrame pleural a derecha y leve a moderado a izquierda, asociado a engrosamiento del intersticio peri bronco vascular bilateral, de septos inter lobulillares y múltiples Nódulos bilaterales. Vasos supraaórticos de configuración y calibre normal. Adenopatías para cardiacas derechas de hasta 8 mms. Linfonodos en ligamento gastrohepatico y adyacente a tronco celiaco de hasta 12 mms.

IMPRESIÓN:
Examen negativo para TEP. El compromiso pulmonar descrito plantea diagnostico de linfangitis carcinomatosa y edema pulmonar, se sugiere control precoz. Derrame pleural bilateral de moderada cuantía a derecha y leve a moderada a izquierda. Adenopatías intra abdominales mayores de 10 mms. de naturaleza indeterminada.